TC de tórax
Descripción de hallazgos: Árbol traqueo-bronquial principal permeable. Pulmones adecuadamente hipoinsuflados, con focos de relleno alveolar en segmento posterior del lóbulo superior y segmento posterior basal del pulmón derecho, mientras que a izquierda se observan en el segmento basal posterior. Leve neumotórax y a derrame pleural derechos, denso. Pericardio sin alteraciones. Corazón levemente aumentado de tamaño. Grandes vasos mediastínicos de trayecto y calibre normales. No se observan linfonodos mediastínicos aumentados de tamaño. A derecha se identifican fracturas costales oblicuas en cuello de segunda; en cuello y cuerpo de la tercera y cuarta; inmediatamente distal al tubérculo costal y cuerpo de la quinta y la sexta; en cuerpo de la séptima; en cuello y cuerpo de la octava; cuello de la novena y cuerpo de la décima Escápulas y vértebras sin lesiones óseas traumáticas.
Impresión diagnóstica: Contusiones pulmonares bilaterales, mayores a derecha, en donde se observa hemoneumotórax leve secundario a múltiples fracturas costales ipsilaterales, que determinan además tórax volante desde la tercera hasta la sexta costilla. Cardiomegalia.